TC de tórax

Hallazgos:
Árbol tráqueo bronquial principal permeable. No se observa foco de condensación. Ya no se observa nódulo subpleural de 5 mm en segmento basal posterior del lóbulo inferior izquierdo visualizado en examen previo. No se observa otros nódulos. Superficies pleurales y pericardio sin alteraciones. Corazón de tamaño normal. Stent en arteria DA. Grandes vasos mediastínicos de calibre y trayecto normales. No se observa linfonodos mediastínicos de tamaño aumentado. Esqueleto torácico sin lesiones líticas ni infiltrativas. Catéter de quimioterapia con extremo distal en aurícula derecha.

Impresión:
Examen sin evidencias de compromiso secundario.